Informe de TC de tórax

Hallazgos:
Estudio de hipertensión pulmonar e hipoxemia crónica. Hallazgos. En el territorio vascular pulmonar no se observan defectos de llene que sugieran trombos. Tronco de la arteria pulmonar aumentada de calibre, mide 37 mm. Corazón con prominencia del VD. La relación VD - VI es mayor de 1. Reflujo de contraste a las venas hepáticas. Aorta de trayecto y calibre conservado. Placas de ateroma en la pared aórtica. Vía aérea permeable. No se observan focos de condensación o nódulos mayores de 5 mm. Atelectasias subsegmentarias bilaterales. Patrón de atenuación en mosaico, posiblemente por redistribución vascular. No se observan nódulos. Pleura normal. Linfonodos mediastínicos e hiliares de tamaño normal. Leve derrame pericárdico. Esófago de grosor conservado. Bocio difuso mayor a derecha. Estructura ósea sin lesiones destructivas o infiltrativas. Colelitiasis.

Impresión diagnóstica:
Examen sin evidencia de tromboembolismo pulmonar. Aumento de calibre del tronco de la arteria pulmonar y hallazgos sugerentes de sobrecarga ventricular derecha concordante con hipertensión pulmonar. Leve derrame pericárdico.